Informe de TC de tórax

Hallazgos:
Examen técnicamente adecuado, con buena opacificación de la arteria pulmonar y sus ramas. No se observan defectos de llene en el árbol arterial pulmonar compatibles con trombos. Leve aumento de calibre del tronco de la arteria pulmonar que mide 30 mm. Aorta muestra un calibre máximo de 29 mm en su porción ascendente. Cámaras cardiacas de tamaño conservado, con relación VD/VI < 1. No se observa derrame pericárdico. Restantes grandes vasos mediastínicos de calibre y trayecto conservados. Árbol traqueo-bronquial principal permeable. No se identifica imágenes de condensación ni nódulos sospechosos. Bandas atelectásicas en segmentos posteriores de los lóbulos inferiores. Derrame pleural laminar bilateral y leve engrosamiento cisural. Los hallazgos en los segmentos visibles del abdomen no han variado significativamente respecto a la tomografía computada de abdomen de 20/04/2018. Resto sin cambios.

Impresión:
Examen sin evidencias de tromboembolismo pulmonar. Leve dilatación del tronco arterial pulmonar. Derrame pleural laminar bilateral.